Informe de TC de tórax

Hallazgos:
Árbol tráqueo-bronquial principal permeable. Grandes vasos mediastínicos de trayecto y calibre normal. Gruesas calcificaciones parietal es aórticas Pulmones bien insuflados, sin imágenes de condensación. En segmento posterior basal del lóbulo inferior izquierdo, se identifica nódulo de 14 mm, denso, ovalado, levemente lobulado. No se observa derrame pleural. No se observa linfonodos mediastínicos aumentados de tamaño. Corazón de tamaño normal.

Impresión diagnóstica:
Nódulo pulmonar de naturaleza indeterminada.